HALLAZGOS: Árbol traqueo-bronquial principal permeable. Engrosamiento bronquial bilateral Pulmones hipoinsuflados, sin imágenes de condensación ni nódulos mayores de 5 mm de diámetro. Trazas de enfisema centro-lobulillar bilateral de leve predominio en lóbulos superiores. Atelectasia lineales en ambos lóbulos inferiores. hidroneumotorax pleural derecho y leve izquierda. Drenaje pleural con extremo distal ubicado en espacio pleural, derecho posterior al lóbulo superior y izquierdo posterior al lóbulo inferior. Moderado neumopericardio el cual produce efecto de masa comprimiendo principalmente el VD. Leve neumomediastino. Corazón de tamaño normal. Difusa ateromatosis aórtica y coronaria calcificada. Grandes vasos mediastínicos de trayecto y calibre normales. Múltiples Linfonodos mediastínicos y hiliares laterales aumentados de tamaño, concordantes con enfermedad linfoproliferativa. Linfonodos axilares izquierdos y cervicales aumentado de tamaño de más grande de hasta el 17 mm de diámetro a nivel axilar. Moderado enfisema subcutáneo tóraco-lumbar, cervical y del brazo derechos el derecho. Esqueleto torácico con cambios degenerativos, sin lesiones traumáticas ni destructivas evidentes.
IMPRESIÓN: Moderado neumopericardio. Leve derrame pleural derecho derecho, laminar izquierdo. Neumotorax escaso a derecha. Leve neumomediastino. Moderado leve - Moderado enfisema subcutáneo tóraco-lumbar cervical y braquial derecho. Múltiples adenopatías mediastínicas, axilares izquierdas y cervicales aumentadas de tamaño, sugerentes a síndrome linfoproliferativo. la línea Trazas de enfisema centrolobulillar bilateral.